TC de tórax
Hallazgos: Examen con marcado artefacto movimiento e hipoinsuflación, en estas condiciones. Árbol traqueo-bronquial principal permeable. Pulmones poco insuflados, sin imágenes de condensación ni nódulos. Tenues áreas de vidrio esmerilado difuso mayor en lóbulos superiores y retículo subpleural en áreas declive, que puede estar en contexto hipoventilatorio. Superficies pleurales y pericardio sin alteraciones. Corazón de tamaño normal. Grandes vasos mediastínicos de trayecto y calibre normales. Ateromatosis aórtica No se observan linfonodos mediastínicos aumentados de tamaño. Esqueleto torácico sin lesiones de aspecto agresivo.
Impresión: Ateromatosis aórtica.